TC de tórax

Hallazgos:
Traquea y bronquios fuentes permeables. Engrosamiento bilateral de las paredes bronquiales y algunas bronquiectasias cilíndricas en la língula y lóbulo superior izquierdo. Han disminuido significativamente las densidades nodulares peribronquiales y micronodulares previamente descritas, especialmente las del lóbulo superior izquierdo. Algunos nodulos pulmonares aislados, el de mayor tamaño de 4 mm. en el segmento superior del lóbulo inferior izquierdo. No se observa focos de condensación. No se observa derrame pleural. Aorta ascendente aumentada de calibre hasta 40 mm. Tronco de la arteria pulmonar mide aproximadamente 34 mm. Corazón de tamaño conservado. Mínima cantidad de líquido pericárdico. Persisten los linfonodos mediastínicos paratraqueales inferiores y subcarinales aumentados de tamaño con calcificaciones puntiformes, así como los hiliares bilaterales también calcificados, determinando estenosis bronquial hiliar, la que no ha variado respecto a estudio previo. Pequeñas imágenes focales hepáticas de aspecto quístico.

Impresión diagnóstica:
Hallazgos compatibles con mediastinitis e hileitis fibrosante, sin cambios respecto a estudio previo. Disminución del compromiso micronodular pulmonar bilateral. Signos de enfermedad de la vía aérea y bronquiectasias izquierdas. Aumento de calibre del tronco de la arteria pulmonar sugerente de hipertensión pulmonar. Dilatación de aorta ascendente.